Informe de TC de tórax

Descripción de hallazgos:
Examen técnicamente adecuado, con buena opacificación de la arteria pulmonar y sus ramas. No se observan defectos de llene en el árbol arterial pulmonar compatibles con trombos. Tronco de la arteria pulmonar de 29 mm de diámetro. Cámaras cardiacas de tamaño conservado, con relación VD/VI < 1. Grandes vasos mediastínicos sin alteraciones. No se observan linfonodos mediastínicos aumentados de tamaño. Superficies pleurales y pericardio sin alteraciones. Árbol traqueo-bronquial principal permeable. Focos de vidrio esmerilado difusos en todos los lóbulos de distribución predominantemente periférica y peribroncovascular mayor hacia las bases. No se identifican áreas de condensaciones. No se identifican nódulos sospechosos. Esqueleto torácico sin lesiones de aspecto agresivo.. Hernia hiatal por deslizamiento.

Impresión:
Examen sin evidencias de tromboembolismo pulmonar. Hallazgos altamente sugerentes de neumonía COVID 19. Hernia hiatal.